INFORME DE TC DE TÓRAX

DESCRIPCIÓN DE HALLAZGOS:
Árbol tráqueo-bronquial principal permeable. Engrosamiento difuso de las paredes bronquiales. En el segmento anterior del LSD, se identifica una masa con centro hipodenso y pequeños focos puntiformes calcificados en su espesor, y que mide 50 x 51 x 64 mm en el diámetro antero-posterior, transverso y longitudinal respectivamente. Esta lesión se extiende al mediastino superior y anterior, y contacta la pared torácica anterior y los vasos mediastínicos adyacentes, los cuales se aprecian permeables. No se observan otro nódulos pulmonares. Extenso enfisema centrolobulillar y paraseptal bilateral y de predominio en ambos lóbulos superiores. Bulas apicales, la mayor de ellas a derecha mide hasta 63 mm. Opacidades en vidrio esmerilado adyacentes a la masa descrita, de aspecto inespecífico. Corazón de tamaño normal. Grandes vasos mediastínicos de trayecto y calibre normal. No se observa derrame pleural. No se observa linfonodos mediastínicos aumentados de tamaño. Adenopatía hiliar derecha de 12 mm en su eje menor. Ascenso del hemidiafragma derecho. Esqueleto sin lesiones destructivas.

IMPRESIÓN:
Masa de aspecto neoplásico en el segmento anterior del LSD, que se extiende al mediastino superior y anterior. Adenopatía hiliar derecha. Extenso enfisema buloso.